DESCRIPCIÓN DE HALLAZGOS: Vía aérea principal permeable. Leve dilatación bronquial cilíndrica en lóbulos inferiores y segmento medial del lóbulo medio. No se observa focos de condensación ni nódulos sospechosos. Bandas atelectásicas bibasales y algunas densidades lineales subpleurales bilaterales inespecíficas. No se visualiza la glándula tiroides. Grandes vasos mediastínicos de calibre conservado. Corazón de tamaño normal, no se observa derrame pericárdico. Sin lesiones óseas de carácter agresivo. No se identifica adenopatías.
IMPRESIÓN DIAGNÓSTICA: Bronquiectasias bibasales.